Tomografía computada de tórax

Descripción de hallazgos:
Árbol traqueo bronquial principal permeable. Algunas secreciones en bronquio principal izquierdo. Lobectomía superior izquierda. Atelectasia parcial del lóbulo medio. Banda atelectásica-fibrosa en porción anterior de la base del pulmón izquierdo. Nódulos y opacidades nodulares en control se encuentran de similares características y tamaños que estudio previo. No se observa nuevos nódulos. Algunas áreas de atrapamiento aéreo periféricas en el pulmón izquierdo. No se observa derrame pleural o neumotórax. Superficies pleurales y pericardio sin alteraciones. Grandes vasos mediastínicos de trayecto y calibre normales. Calcificaciones en arco aórtico. No se observan linfonodos mediastínicos aumentados de tamaño. No se observan lesiones del esqueleto torácico. Aumento de tamaño difuso de la glándula tiroides. Colecistectomizada.

Impresión:
Estabilidad de nódulos pulmonares en seguimiento. Atelectasia parcial del lóbulo medio. Ateromatosis aortica. Bocio difuso.